TC de tórax
Descripción de hallazgos: Se observa una prótesis de válvula aórtica y aparentemente el tercio proximal de la aorta ascendente, donde tiene un calibre de 2.3 cm. La aorta ascendente nativa más distal presenta un calibre de 3.6 cm. El arco aórtico se presente moderadamente calcificado sin dilataciones localizadas. Aorta descendente de calibre normal sin calcificaciones parietales. No se demuestra colecciones ni adenopatías mediastínicas. Corazón de tamaño normal. No observo alteraciones del pericardio. Árbol tráqueo bronquial principal permeable. Bandas atelectásicas en lóbulo inferior derecho, asociado a engrosamiento del aspecto posterior de la pleura, no calcificado. No observo nódulos pulmonares ni signos de enfermedad intersticial. Cerclaje de alambre esternal, consolidación ósea madura del esternón. En forma incidental los cortes incluyen abdomen demuestran una imagen calcificada vesicular compatible con Colelitiasis.
Impresión: Control de reemplazo valvular aórtico. Ateromatosis calcificada moderada del arco aórtico. Colelitiasis.